Informe de TC de tórax
Hallazgos: Árbol tráqueo-bronquial principal permeable. Grandes vasos mediastínicos de trayecto y calibre normal. Placas calcificadas en las paredes aorticas. Pulmones bien insuflados, sin sombras de condensación ni nódulos. No se observa derrame pleural. Linfonodo mediastínico paratraqueal inferior izquierdo y aorto pulmonar de aproximadamente 1 cm de diámetro en el eje menor. Corazón de tamaño normal. Aumento de grosor mamelonado de las paredes esofágicas en su tercio medio, en una extensión de aproximadamente 5 cm de longitud, con dilatación de éste hacia proximal. No se observa imágenes categóricas de invasión de estructuras vecinas. Pequeña formación quistica en el neuroforamen derecho de D10, compatible con quiste radicular.
Impresión: Neo esofágico. Ateromatosis calcica aortica